Informe de TC de tórax
Descripción de hallazgos: Se logra adecuado contraste a nivel de arteria pulmonar y ramas segmentarias. No se observan defectos de llene sugerentes de trombos. Arteria pulmonar a nivel de la bifurcación de calibre normal. Mide 26 mm de diámetro. Cámaras cardiacas de tamaño normal, sin desviación de septo y con relación VD/VI menor a 1. Derrame pericárdico de baja densidad y severa cuantía. Grandes vasos mediastínicos de trayecto y calibre conservado. Moderado relujo del contraste a venas hepáticas. Aumento de la densidad del tejido adiposo mediastínico superior. No se observa colecciones ni neumomedistino. Derrame pleural bilateral de leve cuantía, mayor a izquierda. No se observa linfonodos mediastínicos aumentados de tamaño. Árbol tráqueo-bronquial principal permeable. Pulmones sin imágenes de condensación. Atelectasias parciales de lóbulos inferiores, con mayor compromiso a izquierda. Nódulos pulmonares de 4 mm en segmento superior y 5 mm en segmento basal lateral del lóbulo inferior derecho.
Impresión diagnóstica: Examen sin evidencia actual de tromboembolismo pulmonar. Derrame pericárdico de severa cuantía. Derrame pleural bilateral de leve cuantía mayor a izquierda. Atelectasias parciales de los lóbulos inferiores.